Informe de TC de tórax
Descripción de hallazgos: En el territorio vascular pulmonar no se observan defectos de llene que sugieran tromboembolismo. El tronco de la arteria pulmonar principal mide 23 mm. Corazón aumentado de tamaño a expensas de las cavidades izquierdas. La relación ventrículo derecho-ventrículo izquierdo es menor de 1. Aorta de calibre normal. Troncos supraaórticos normales. Linfonodos mediastínicos sin alteraciones. Tráquea y bronquios permeables, de calibre normal. Leve engrosamiento bronquial bilateral que puede estar dado por edema intersticial. Opacidades hipoventilatorias basales bilaterales. No se observan focos de condensación.
Impresión: Examen negativo para tromboembolismo pulmonar. Signos de edema intersticial Cardiomegalia.